Tomografía computada de tórax
Hallazgos: Árbol traqueo-bronquial principal permeable. Pulmones adecuadamente insuflados, sin imágenes de condensación ni nódulos. Enfisema centrilobulillar de predominio en lóbulos superiores. Superficies pleurales y pericardio sin alteraciones. Corazón de tamaño normal. Aorta ascendente, arco aórtico y aorta descendente de trayecto y calibre normales. A nivel de la porción proximal de la aorta abdominal, a la altura de la crura diafragmática, se observa una severa disminución del calibre de la aorta, existiendo una trifurcación vascular que da origen a las arterias renales y a un tronco arterial común para el tronco celiaco y la arteria mesentérica superior. Distal a esto la aorta abdominal continúa disminuida de calibre, de trayecto tortuoso, con calcificaciones parietales. Todas las ramas descritas se encuentran permeables. Leve ateromatosis cálcica del arco aórtico. Linfonodos mediastínicos de tamaño normal. Esqueleto torácico sin lesiones. Nódulo suprarrenal izquierdo de 27 mm, con realce heterogéneo, con áreas de densidad de tejido adiposo.
Impresión: Los hallazgos descritos en relación a la aorta abdominal impresionan presentarse en el contexto de un síndrome displásico mesoaórtico. Enfisema centrilobulillar. Nódulo suprarrenal izquierdo de naturaleza indeterminada. Se sugiere caracterizar con RM de glándulas suprarrenales.